INFORME DE TC DE TÓRAX
DESCRIPCIÓN DE HALLAZGOS: Dispositivo metálico tipo Amplatzer de cierre de CIA sin flujo residual. Leve hipoquinesia del tercio apical y del ápex del VI. Motilidad del VD conservada. Drenaje venoso sistémico y pulmonar normal, no se demostró otros cortocircuitos. Tracto de salida del VI amplio. Análisis de arterias coronarias: Se identifica anomalía coronaria, observando una coronaria única y origen anómalo de la coronaria derecha en la arteria descendente anterior, con un trayecto pre pulmonar, inmediatamente distal a la primera diagonal. Trifurcación del tronco coronario izquierdo, con rama intermedia de moderada importancia, sin lesiones. Hay codominancia. - Coronaria derecha: Evaluable en todo su trayecto, desde el nacimiento en la descendente anterior hasta el surco interventricular posterior, sin artefactos. No se observa placas de ateroma ni zonas de estenosis. - Tronco izquierdo: Evaluable en todo su trayecto, sin artefactos. No se observa placas de ateroma ni zonas estenóticas. - Descendente anterior: Evaluable en todo su trayecto, sin artefactos. No se observa placas de ateroma ni zonas estenóticas Arteria diagonal permeable. - Circunfleja: Evaluable en todo su trayecto, sin artefactos. No se observa placas de ateroma ni zonas estenóticas. Arteria obtusa marginal permeable. La impregnación del medio de contraste es homogénea, sin focos de hipodensidad. Válvulas mitral y aórtica de grosor conservado. El tracto de salida del ventrículo izquierdo es normal. Las medidas de la raíz aortica son las siguientes: · Anillo valvular: 23 mm · Región sinusal: 29 mm · Unión sino-tubular: 23 mm · Aorta ascendente: 32 mm El tronco de la arteria pulmonar mide 25 mm. Ramas principales e intrapulmonares permeables, no se demostró tromboembolismo. Parénquima pulmonar visible sin alteraciones.
IMPRESIÓN: Anomalía coronaria, consistente en una coronaria única y origen anómalo de la CD desde la DA con curso prepulmonar, que corresponde a una anomalía no hemodinámicamente significativa. CIA tratada con dispositivo de cierre percutáneo, sin flujo residual.